INFORME DE TC DE TÓRAX
ANTECEDENTES : Control de nódulos pulmonares. Se dispone de tomografía computada previa del 27-12-13 para comparar. HALLAGOS: Tráquea y bronquios principales permeables. Signos de lobectomía inferior izquierda. No se observan signos de condensación. Nódulo en vidrio esmerilado del segmento ápico posterior del lóbulo superior izquierdo de 6 mm. en vidrio esmerilado (imagen 41). Nódulo sólido en el segmento superior del lóbulo inferior izquierdo de 6 mm. (imagen 56). Nódulo en vidrio esmerilado en este mismo segmento, de aproximadamente 4 mm. (imagen 64). Nódulo calcificado del lóbulo superior derecho sin variación (imagen 35). No se observa linfonodos mediastínicos aumentados de tamaño. No se observa derrame pleural. Corazón de tamaño normal. Grandes vasos mediastínicos de trayecto y calibre conservados.
IMPRESIÓN DIAGNÓSTICA: Control de nódulos pulmonares, sin cambios significativos.